TC de tórax
Hallazgos: Adecuada opacificación de la aorta y sus ramas principales. No se observan alteraciones parietales ni luminales en las estructuras vasculares evaluadas. Grandes vasos mediastínicos de trayecto y calibre normales. Calcificaciones parietales en el cayado aórtico. Corazón de tamaño normal. Árbol tráqueo-bronquial principal permeable. Pulmones bien insuflados, sin sombras de condensación ni nódulos. Pequeñas placas de engrosamiento pleural de carácter inespecifico. No se observa derrame pleural. Algunos linfonodos mediastínicos prevasculares, carinales y aortopulmonar, menores a 7 mm.
Impresión: Placa de ateroma calcificado del arco aortico. Leve engrosamiento pleural inferior izquierdo ¿cicatricial? Se sugiere controlar en tiempo prudencial